Tomografía computada de tórax
Antecedentes: Aadenopatías cervicales en estudio.
Hallazgos: Tráquea y bronquios de calibre normal, permeables. No se identifican lesiones nodulares pulmonares ni áreas de condensación. No hay evidencias de derrame pleural. Corazón de tamaño normal. Arteria pulmonar de calibre conservado. Aorta de calibre y trayecto normales. Vena cava superior permeable. Tronco vasculares supraaórticos sin alteraciones. No se identifican adenopatías en grupos cervicales bajos en mediastino evaluable. Pared del tórax sin alteraciones. No se identifican lesiones óseas.
Impresión diagnóstica: Examen sin hallazgos de significado patológico.